Tomografía computada de tórax

Hallazgos:
Adecuado contraste de la arteria pulmonar y sus ramas, defecto de llenado lineal central en ramas para el segmento lingular, compatibles con trombo. Tronco de la arteria pulmonar aumentado de calibre hasta 34 mm. Corazón de tamaño normal. Calcificaciones en arterias coronarias. No se observa derrame pericárdico. No se identificó derrame pleural ni adenopatías. Tampoco nódulos sólidos en el mediastino anterior. Tiroides aumentada de tamaño, con un nódulo hipodenso pequeño en el lóbulo izquierdo. Aorta torácica permeable y de calibre normal, con placas de ateroma calcificadas y no calcificadas, así como en troncos supraaórticos. Prótesis metálica en venas braquiocefálica derecha y cava superior, permeable, con diámetro transverso mínimo de 7 mm a nivel braquiocefálico. Sonda enteral avanzada a estómago. Atelectasia de gran parte de los lóbulos inferiores, mayor a izquierda. Vía aérea principal permeable. Tubo traqueal con extremo distal a 30 mm de la carina. Focos de condensación pequeños parcheados mal definidos, asociados algunas densidades en vidrio esmerilado que comprometen los segmentos medial y lateral del lóbulo medio, superior y basal anterior del lóbulo inferior derecho. Otros focos de vidrio esmerilado más pequeños en la língula. Catéter central periférico derecho con extremo distal en vena braquiocefálica derecha. Sin lesiones óseas de carácter agresivo.

Impresión diagnóstica:
Tromboembolismo pulmonar subsegmentario lingular. Dilatación de la arteria pulmonar, que puede reflejar hipertensión pulmonar. Focos de condensación de lóbulo medio, língula y lóbulo inferior derecho. Atelectasia de lóbulos inferiores. Bocio y nódulo tiroideo izquierdo. Ateromatosis aortocoronaria.